Hallazgos: Árbol traqueo bronquial principal permeable. El nodulo basal medial del LII ya no se ve y en su lugar hay una imagen lineal hiperdensa de aspecto postquirurgico. El resto de los nódulos pulmonares que fueron descritos en el estudio previo persisten: Nódulo de 14 mm. de segmento anterior del LSI. Nódulos de 11,5 y 4,5 mm. en segmento superior del LID. Nódulo de 15 mm. en segmento basal posterior del LII. Nódulos de 10 y 4 mm. en segmento basal posterior del LID. No han aparecido adenopatías mediastinicas. Resto sin variacion.
Impresión: Control de neoplasia diseminada, múltiples Nódulos pulmonares, uno de ellos extraído por cirugía, el resto no ha variado en forma significativa.